Descripción de hallazgos: Arbol traqueobronquial principal permeable. Grandes vasos mediastínicos de trayecto y calibre normal. Pulmones adecuadamente insuflados sin imágenes de condensación ni nódulos mayores a 3 mm. No se observa derrame pleural ni neumotórax. No se observan linfonodos mediastínicos aumentados de tamaño. Corazón de tamaño normal. No se observa derrame pericárdico. Nódulo tiroideo izquierdo de 4 mm. Pequeño quiste hepático de 9 mm
Impresión: Nódulo tiroideo. Quiste hepático. Resto del examen sin hallazgos de significado patológico.